ANTECEDENTES CLÍNICOS: Sospecha de sarcoidosis, artritis en estudio.
DESCRIPCIÓN DE HALLAZGOS: Vía aérea principal permeable. No se observa focos de condensación ni nódulos pulmonares sospechosos. Bandas atelectásicas bibasales, mayores a derecha. No se observa derrame pleural. Grandes vasos mediastínicos permeables. Placas de ateroma parcialmente calcificadas parietales aórticas, algunas de superficie ulcerada en la aorta descendente; pequeña dilatación sacular medial de la aorta descendente hasta 29 mm a la altura de la vena pulmonar inferior izquierda. Tronco de la arteria pulmonar de calibre normal, mide 29 mm. Corazón de tamaño normal. Extensas calcificaciones en arterias coronarias. No se observa derrame pericárdico. No se observan adenopatías mediastínicas ni hiliares. Linfonodos axilares izquierdos de hasta 16 mm, de morfología conservada. Ascenso de la cúpula frénica derecha. Fracturas costales antiguas del 6º a 9º arcos laterales derechos con pseudoartrosis. Fracturas del quinto al séptimo arco costales anteriores izquierdos consolidadas. No se observa lesiones óseas de carácter agresivo. Acuñamiento vertebral de T8.
IMPRESIÓN: Ateromatosis aortocoronaria. Pequeño aneurisma de aorta descendente torácica. Atelectasias bibasales. Adenopatías axilares izquierdas. Acuñamiento de T8.